Hallazgos:
Examen técnicamente adecuado, con buena opacificación de la arteria pulmonar y sus ramas. No se observa defectos de llene en el árbol arterial pulmonar compatibles con trombos. Tronco de la arteria pulmonar de 30 mm de diámetro. Cámaras cardiacas de tamaño conservado, con relación VD/VI < 1. Calcificaciones coronarias. Restantes vasos mediastínicos sin alteraciones. Catéter venoso yugular derecho con extremo distal en vena cava superior. No se observa linfonodos mediastínicos aumentados de tamaño. Árbol traqueo-bronquial principal permeable. Elevación del hemidiafragma derecho, con atelectasia parcial del lóbulo inferior derecho. No se aprecia nódulos sospechosos. Superficies pleurales y pericardio sin alteraciones. Esqueleto torácico sin lesiones traumáticas ni infiltrativas evidentes. Sonda enteral con extremo distal en fondo gástrico.

Impresión:
Examen sin evidencias de tromboembolismo pulmonar. Ateromatosis coronaria.